Informe de TC de tórax

Descripción de hallazgos:
Derrame pleural derecho basal y posterior con distribución que sugiere algún grado de loculación. Dos drenajes pleurales a derecha, uno con su extremo distal en el vértice y aspecto anterior del hemitórax, el segundo en tercio medio con su extremo distal sin relación con el derrame antes mencionado. Tubo endotraqueal en posición adecuada. Línea venosa insinuándose en aurícula derecha. Foco de condensación en el lóbulo inferior izquierdo. También se observa condensación de menor tamaño en el segmento basal del lóbulo inferior derecho, posiblemente por atelectasia pasiva secundaria al derrame pleural. Atelectasia del segmento anterior del lóbulo superior derecho y segmento medial del lóbulo medio. Adyacente a ello se observan pequeñas colecciones de gas paramediastínico. Clips metálicos en mediastino (antecedente de resección de tumor reciente). El árbol traqueo bronquial principal se observa permeable. Enfisema subcutáneo de la pared torácica.